Tomografía computada de tórax

Descripción de hallazgos:
Se ha resecado la masa mediastínica anterior, vista en los estudios previos, sin identificarse masas en el lecho quirúrgico. El nódulo con densidad de partes blandas mediastínico anterior descrita tomografías previas, ubicado por delante de la aorta ascendente mide 10 mm, sin cambios significativos de tamaño, aunque actualmente con densidad de líquido. Árbol tráqueo bronquial principal permeable. Material de sutura y atelectasias en el segmento lingular y los segmentos basales del lóbulo inferior izquierdo, de similar magnitud. No se identifica nódulos pulmonares sospechosos. Derrame pleural laminar izquierdo. Troncos supraaórticos permeables y de calibre normal. Corazón de tamaño normal. Leve derrame pericárdico. No se observa linfonodos mediastínicos aumentados de tamaño. Esqueleto torácico sin lesiones infiltrativas. Reservorio de quimioterapia pectoral derecho con extremo distal de catéter en vena cava superior.

Impresión:
Tumor mediastínico resecado, sin evidencias de recidiva local. Derrame pleural laminar izquierdo y mínimo derrame pericárdico. Nódulo mediastinico anterior, sin cambios significativos de tamaño.